TOMOGRAFÍA COMPUTADA DE TÓRAX

HALLAZGOS:
Árbol traqueobronquial principal permeable. Pequeña opacidad nodular peribronquiolar de 3 mm en segmento superior del lóbulo inferior izquierdo (imagen 155), sin cambios desde 2017. Han aparecido pequeños focos de vidrio esmerilado peribroncovasculares en lóbulo medio y segmento superior del lóbulo inferior derecho. Leve enfisema pulmonar paraseptal. Pleura y pericardio sin alteraciones. Grandes vasos mediastínicos de calibre normal. Placas de ateroma parcialmente calcificadas parietales aórticas. Corazón de tamaño normal. No identifico linfonodos mediastínicos aumentados de tamaño No se observa lesiones óseas de aspecto agresivo. Reservorio de quimioterapia subcutáneo pectoral derecho, con extremo de catéter en la unión cavo atrial. Nódulo ovalado con densidad de tejido adiposo en el músculo deltoides derecho, de aproximadamente 43 mm en su eje mayor en el plano axial, bien delimitado. Calcificación puntiforme dermo-epidérmica en región pectoral derecha, inespecífica.

IMPRESIÓN:
Sin evidencia de diseminación torácica. Pequeños focos de vidrio esmerilado en el pulmón derecho, que pueden ser de origen inflamatorio. Leve enfisema pulmonar. Ateromatosis aórtica. Lesión de estirpe lipomatosa deltoidea derecha.